Informe de TC de tórax

Descripción de hallazgos:
Vía aérea principal permeable. Nódulo en vidrio esmerilado puro, de 22 mm, con componente sólido menor de 5 mm en el segmento apical del lóbulo superior derecho (imagen 42). Pequeños nódulos subpleurales de entre 3 y 4 mm en ambos campos (imagen 51, 69, 111, 121, 123) de aspecto inespecífico. No se identifica derrame ni engrosamientos pleurales. Corazón de tamaño normal. Grandes vasos mediastínicos de calibre normal. Reservorio de quimioterapia ingresando por vía subclavia izquierda. No se observan adenopatías mediastínicas ni hiliares. Esófago de calibre normal. Tiroides de aspecto normal. Espondilosis y discopatía degenerativa multisegmentaria.

Impresión diagnóstica:
Nódulo sub sólido del lóbulo superior derecho, se sugiere controlar con tomografía computada en tres meses. Pequeños nódulos sólidos subpleurales de naturaleza indeterminada.